HALLAZGOS:
Examen técnicamente adecuado, con buena opacificación de la arteria pulmonar y sus ramas. No se observan defectos de llene en el árbol arterial pulmonar compatibles con trombos. Tronco de la arteria pulmonar de 30 mm de diámetro. Cámaras cardíacas de tamaño conservado, con una relación VD/VI menor a 1. Arteria carótida común izquierda con origen en el tronco braquiocefálico, variante anatómica. Vía aérea central permeable. No se observa focos de condensación. Se identifica incontables nódulos pulmonares sólidos, bilaterales, de distribución aleatoria, asociados a adenopatías paratraqueales, subcarinales y paraesofágicas de hasta 23 mm, hallazgos que sugieren como primera posibilidad una diseminación metastásica secundaria. No se observa derrame pleural ni pericárdico. Esqueleto torácico sin lesiones infiltrativas evidentes. En cortes visibles de abdomen se observan adenopatías retroperitoneales y retrocrurales izquierdas de hasta 14 mm.

IMPRESIÓN:
Examen negativo para TEP. Nódulos pulmonares bilaterales, asociado a adenopatías mediastínicas y retroperitoneales, que sugieren como primera posibilidad un compromiso metastásico secundario.